TC DE TÓRAX
HALLAZGOS: Vía aérea principal permeable. No se observan nódulos pulmonares ni imágenes de condensación. Pequeñas atelectasias subsegmentarias bibasales. Superficies pericárdicas sin alteraciones. Corazón de tamaño normal. Grandes vasos mediastínicos de trayecto y calibre normal. El tronco de la arteria pulmonar mide 24 mm. y la aorta ascendente mide 29 mm. No se observan linfonodos mediastínicas mayores a 10 mm. En T10 y T11 imagen hipodensas redondeadas, compatibles con hemagioma.
IMPRESIÓN: Examen sin evidencias de diseminación.